HALLAZGOS: Árbol tráqueo-bronquial principal permeable. Grandes vasos mediastínicos de trayecto y calibre normal. Pulmones bien insuflados, sin sombras de condensación. En el segmento superior del lobulo inferior derecho se identifica dos nodulos calcificados, uno de 2 cm y el otro de 0,8 cm. En el segmento basal lateral del lobulo inferior derecho, se observa un nódulo no calcificado de 5 mm. No se observa derrame pleural. No se observa linfonodos mediastínicos aumentados de tamaño. Corazón de tamaño normal.
IMPRESIÓN DIAGNÓSTICA: Nódulos pulmonares calcificados de aspecto benigno en el segmento superior del lobulo inferior derecho. Pequeño nódulo pulmonar de aspecto inespecifico en el segmento basal lateral del lobulo inferior derecho.